Informe de TC de tórax
Hallazgos: Árbol traqueo bronquial principal permeable. Cambios post quirúrgicos de lobectomía inferior izquierda que determina disminución de volumen del pulmón ipsilateral. No se observan focos de condensación ni nódulos sospechosos. Leve derrame pleural izquierdo, sin engrosamientos nodulares, de aspecto residual. Corazón de tamaño normal. Grandes vasos mediastínicos de trayecto y calibre habitual. No se identifican linfonodos mayores a 10 mm hiliares ni mediastínicos. Esqueleto torácico sin lesiones destructivas.
Impresión: Control de Ca pulmonar operado sin evidencias de recidiva local o diseminación intratorácica. Leve derrame pleural izquierdo de aspecto residual.